Tomografía computada de tórax

Antecedentes:
Neumonía covid. Obs tromboembolismo pulmonar.

Hallazgos:
En el territorio vascular pulmonar no se observan defectos de llene que sugieran trombos. El tronco de la arteria pulmonar mide 20 mm. Corazón de tamaño normal, sin signos sobrecarga derecha. Aorta de trayecto y calibre conservado. Leve derrame pericárdico Vía aérea permeable. Extensas opacidades en vidrio esmerilado bilaterales multifocales, algunas de ellas confluentes, con áreas de relleno alveolar en el lóbulo inferior derecho, que compromete todos los lóbulos que afectan entre 50 - 60% del volumen pulmonar. No se observan nódulos ni derrame pleural. Linfonodos hiliares y mediastínicos aumentados de tamaño con 90 reactivo. Esófago de grosor conservado. Barra de estabilización de columna dorso lumbar.

Impresión diagnóstica:
Hallazgos compatibles con neumonía covid con extenso compromiso parenquimatoso bilateral. Examen sin evidencia de tromboembolismo pulmonar.